Informe de TC de tórax

Hallazgos:
Vía aérea principal permeable. No se observa nódulos pulmonares de carácter sospechoso. Han aparecido focos de condensación peribroncovasculares en los segmentos basal lateral del lóbulo inferior derecho, basal posterior del lóbulo inferior izquierdo y medial del lóbulo medio, de márgenes mal definidos, que determinan leve retracción bronquial y se acompañan de opacidades parcheadas en vidrio esmerilado que comprometen las regiones más caudales del lóbulo medio, língula y lóbulos inferiores. No se observa derrame pleural. Grandes vasos mediastínicos permeables y de calibre normal. Reservorio de quimioterapia subcutáneo pectoral derecho, con extremo de catéter en vena cava superior. Corazón de tamaño normal, no se observa derrame pericárdico. Linfonodos mediastínicos normales. Pequeñas hernias diafragmáticas posteriores, con contenido adiposo, sin signos de complicación. Sin lesiones óseas de carácter agresivo. Pequeños focos escleróticos costales y en cabeza humeral derecha, posiblemente focos de enostosis.

Impresión:
Sin evidencia de diseminación torácica. Aparición de focos de condensación y vidrio esmerilado pulmonares bibasales, pudieran ser secundarios al tratamiento (neumonitis actínica, neumonía organizada).